Tomografía computada de tórax
Descripción de hallazgos: Árbol traqueo-bronquial principal permeable. Pulmones sin imágenes de condensación. Algunas bronquiolectasias en la língula y segmentos basales posteriores de ambos lóbulos inferiores. Línea subpleural en LID de aspecto cicatricial. No se observan nódulos mayores a 4 mm. Nódulo sólido subpleural de 3 mm (imagen 100) en segmento lateral del LM. Opacidades basales posteriores probablemente secundarias a hipoinsuflación. Superficies pleurales y pericardio sin alteraciones. Corazón de tamaño normal. Grandes vasos mediastínicos de trayecto y calibre normales. Masa redondeada de hasta 26 mm de diámetro en cuadrantes externos de mama izquierda. Adyacente a ésta se observa un conglomerado de adenopatías, la de mayor tamaño de 20 mm en la en región axilar superficial y profunda izquierda una adenopatía retropectoral izquierda de 12 mm. No se observan linfonodos mediastínicos aumentados de tamaño. Tiroides aumentada de tamaño. Cambios degenerativos de la columna dorsal. Esqueleto torácico sin lesiones traumáticas ni infiltrativas evidentes.
Impresión: Masa de aspecto tumoral en región mamaria izquierda asociada a adenopatías ipsilaterales, compatible con diagnóstico de referencia. Bocio difuso.